Informe de TC de tórax
Antecedentes clínicos de control de salud. Hallazgos. Tráquea y bronquios de calibre normal, permeables. Atelectasia subsegmentaria lingular. Mayor densidad en bases pulmonares mayor a derecha probablemente determinado por fenómenos hipoventilatorios. Pequeños granulomas calcificados bilaterales. No se identifican áreas de condensación ni otras lesiones nodulares pulmonares. No se observa derrame pleural. Corazón de tamaño normal. Arteria pulmonar de 26 mm, con una relación aortopulmonar igual a 1. Calcificación en arterias coronarias. Aorta de calibre normal. Tronco vasculares supraaórticos permeables. Bocio difuso que impronta en mediastino superior. Leve ascenso la unión esofagogástrica. No se identifican adenopatías en mediastino. No hay evidencias de lesiones óseas destructivas. Osteopenia difusa y cambios degenerativos de la columna dorsal. Esteatosis hepática difusa.
Impresión: Leves calcificaciones en arterias coronarias. Bocio difuso. Pequeña hernia hiatal. Moderada esteatosis hepática difusa. Atelectasias basales.